TC de tórax
Hallazgos: Tráquea con estenosis subglótica de 16 mm de longitud; hacia distal la vía aérea principal se encuentra permeable, con algunas secreciones traqueobronquiales. Tubo traqueal con extremo distal a 24 mm de la carina. Pulmones bien insuflados. Presentan alteración difusa caracterizada por opacidades reticulares, opacidades en vidrio esmerilado y escasos focos de relleno alveolar que comprometen todos los segmentos pulmonares, de distribución predominantemente periférica. En el segmento basal lateral del lóbulo inferior izquierdo se identifica imagen tubular de 23 mm con nivel hidroaéreo. No se observa derrame pleural ni pericárdico. Corazón de tamaño normal. Ateromatosis coronaria. Dilatación del tronco de la arteria pulmonar, mide 34 mm, asociado a discreta dilatación de sus ramas en los lóbulos superiores e inferiores. Restantes grandes vasos mediastínicos de calibre normal, permeables. No se identifican adenopatías. No se observan lesiones óseas de aspecto agresivo. Catéter epicutáneo izquierdo con extremo distal en vena cava superior. Sonda gástrica con extremo distal en el fondo. Tiroides aumentada de tamaño.
Impresión diagnóstica: Alteración pulmonar intersticial, sin caracteres de especificidad. Imagen tubular con nivel hidroaéreo en el lóbulo inferior izquierdo, puede corresponder a neumatocele, se sugiere controlar. Dilatación de la arteria pulmonar y de sus ramas en cuatro lóbulos, compatibles con hipertensión pulmonar. Ateromatosis coronaria. Estenosis de la tráquea subglótica.